Hallazgos: Arbol tráqueo bronquial principal permeable. Leve engrosamiento pleural derecho laminar. Grandes vasos mediastínicos de trayecto y calibre normales. Calcificaciones parietales aórticas y coronarias. Corazón de tamaño aumentado, con leve derrame pericárdico. Pulmones bien insuflados, sin imágenes de condensación o nódulos. Derrame pleural laminar derecho y pequeña condensación subpleural. Linfonodos mediastínicos aumentados en número, los mayores miden hasta 7 mm. en el eje menor. Espondilosis dorsal.
Impresión: Cardiomegalia con leve derrame pericárdico. Ateromatosis cálcica aórtica y coronaria. Derrame pleural derecho laminar.